TC DE TÓRAX

HALLAZGOS:
Arbol traqueo bronquial principal permeable. Tubo endotraqueal en posición adecuada. Línea venosa en vena cava superior. Sonda enteral avanzada hasta abdomen. Derrame pleural laminar bilateral. En el segmento superior y en segmentos basales de los lóbulos inferiores se observa algunas imágenes aisladas de atenuación en vidrio esmerilado, inespecíficas. No se observa foco de condensación. No se observan nódulos pulmonares. Las estructuras vasculares mediastínicas no presentan alteraciones. Cámaras cardiacas de tamaño normal. Escaso neumomediastino.

IMPRESIÓN:
Opacidad en vidrio esmerilado en los segmentos pulmonares mencionados de naturaleza inespecífica.